TC DE TÓRAX
DESCRIPCIÓN DE HALLAZGOS: Árbol traqueo-bronquial principal permeable, con secreciones traqueobronquiales y discreto engrosamiento de paredes bronquiales. No se observa focos de condensación. Han aparecido tenues opacidades en vidrio esmerilado peribroncovasculares en los lóbulos superiores. El nódulo sólido en el segmento superior del lóbulo inferior derecho (imagen 175) no ha presentado variaciones de forma ni tamaño, mide 5 mm. No han aparecido nuevos nódulos. Bandas atelectásicas en ambas bases. Superficies pleurales y pericárdica sin alteraciones. Corazón de tamaño normal. Grandes vasos mediastínicos de calibre y trayecto normales, con placas de ateroma calcificadas en la aorta y del origen de los vasos supraaórticos. No se observa linfonodos mediastínicos ni hiliares aumentados de tamaño. Esqueleto torácico sin lesiones traumáticas ni infiltrativas evidentes.
IMPRESIÓN DIAGNÓSTICA: Nódulo sólido del lóbulo inferior derecho, estable. Tenues focos de vidrio esmerilado en lóbulos superiores, posiblemente de origen inflamatorio. El resto del estudio sin nuevos hallazgos para consignar.